TC de tórax

Hallazgos:
Osteopenia difusa. Se observan múltiples lesiones focales osteolíticas, la mayoría de aspecto agresivo, en el esqueleto torácico (columna dorsal, arcos costales y esternón) , en la columna cervical y lumbar. Destacan por su tamaño la lesión del manubrio esternal de hasta 22 mm, la del arco anterior de la séptima costilla derecha que mide hasta 25 mm, y del arco anterior de la quinta costilla izquierda que alcanza un diámetro mayor de 17 mm. Algunas de las lesiones vertebrales se asocian a masa de partes blandas paravertebrales. Otras comprometen la cortical del canal medular, destacando la del cuerpo de D3. También se aprecian lesiones osteolíticas en la clavícula izquierda y escapula derecha Múltiples fracturas costales derechas e izquierdas en diferentes etapas de evolución. Campos pulmonares sin focos de condensación evidentes ni nódulos mayores de 3 mm. Engrosamiento nodular pleural posterior derecho, inespecífico. Corazón de tamaño normal. Principales vasos mediastínicos de calibre normal. Glándula tiroides significativamente aumentada de tamaño, con prolongación mediastínica del lóbulo derecho.

Impresión:
Lesiones osteolíticas del esqueleto torácico, columna cervical y lumbar, de aspecto agresivo. Considerar en el diagnóstico diferencial mieloma y menos probablemente implantes secundarios. Fracturas costales bilaterales en diferentes etapas evolutivas Aumento de volumen tiroideo asimétrico, mayor a derecha, con proyección intratorácica Engrosamiento nodular pleural derecho, inespecífico.